Hallazgos: Tubo traqueal a 49 mm de la carina, bien posicionado. Tráquea y bronquios fuentes permeables. Repermeabilización del bronquio lobar inferior derecho, con escasa secreciones en control actual y consecuente reexpansión parcial de segmentos basales derechos. En comparación a estudio previo se ha hecho evidentes nuevas opacidades en vidrio esmerilado en lóbulo superior izquierdo y língula. Ha aumentado de tamaño una condensación nodular del lóbulo inferior izquierdo. La consolidación nodular del lóbulo superior derecho, marginada por vidrio esmerilado permanece estable. Han disminuido las áreas de condensación en lóbulos medio e inferior derechos. Derrame pleural bilateral leve, de similar cuantía. No se observa derrame pericárdico. Adenopatías subcarinal e hiliares bilaterales, sin cambios significativos. Catéteres yugulares bilaterales con extremos en vena cava superior, sin cambios de posición. Sonda enteral en situación infradiafragmática. Resto del estudio sin cambios significativos.
Impresión diagnóstica: Control de neumonía multifocal bilateral, observando leve aumento de las opacidades en vidrio esmerilado del lóbulo superior izquierdo y língula, así como del área de condensación del lóbulo inferior izquierdo. El campo pulmonar derecho muestra disminución de las áreas de condensación del lóbulo medio e inferior. Repermeabilización del bronquio del lóbulo inferior derecho, con consecuente leve reexpansión de los segmentos basales. Derrame pleural bilateral leve, de similar cuantía. Resto del examen sin cambios significativos.